Informe de TC de tórax
Hallazgos: Tráquea y bronquios principales permeables. Los nódulos pulmonares que se controlan no muestran cambios significativos de tamaño. No han aparecido nódulos nuevos. Enfisema paraseptal apical bilateral, sin cambios. No se observan focos de condensación. Superficies pleurales y pericardio sin alteraciones. Corazón de tamaño normal. Grandes vasos mediastínicos de trayecto y calibre normales. Reservorio de quimioterapia en pared torácica superior derecha con extremo distal del catéter en vena cava superior. No se observan linfonodos mediastínicos aumentados de tamaño. Esqueleto torácico sin lesiones traumáticas ni infiltrativas evidentes.
Impresión diagnóstica: Examen sin cambios signiicativos respecto a estudio previo.